Descripción de hallazgos: La aorta ascendente no presenta calcificaciones ni otras alteraciones evidentes en este estudio no contrastado. La cara posterior del esternón no contacta estructuras cardíacas o vasculares mayores en mediastino existen un plano de clivaje adiposo. Árbol traqueo-bronquial principal permeable. Leve engrosamiento de paredes bronquiales. No se observa imágenes de condensación ni nódulos sospechosos. Superficie pleural y pericardio sin alteraciones. Corazón de tamaño normal. Placas ateromatosas calcificadas de vasos coronarios. No se identifica linfonodos mediastínicos aumentados de tamaño. Esqueleto torácico sin lesiones traumáticas ni infiltrativas evidentes. Hernia hiatal.
Impresión diagnóstica: Ateromatosis aórtica y de vasos coronarios.